Hallazgos:
Examen técnicamente adecuado, con buena opacificación de la arteria pulmonar y sus ramas. No se observan defectos de llene en el árbol arterial pulmonar compatibles con trombos. Tronco de la arteria pulmonar de 24 mm de diámetro. Cámaras cardiacas de tamaño conservado, con relación VD/VI < 1. Grandes vasos mediastínicos sin alteraciones. No se observan linfonodos mediastínicos mayores de 10 mm. Superficies pleurales sin alteraciones. No se identifica derrame pericárdico. Árbol traqueo-bronquial principal permeable. Bronquiectasias cilíndricas bibasales sin variaciones. Pulmones adecuadamente insuflados, sin imágenes de condensación ni nódulos. Persiste sin cambios significativos el fino retículo periférico basal posterior izquierdo con escasas bronquiolectasias por tracción. Atelectasias lineales del segmento basal posterior del LII y del anterior del LSD, sin variaciones. Esqueleto torácico sin lesiones de aspecto agresivo.

Impresión:
Examen sin evidencias de tromboembolismo pulmonar. Resto sin variaciones significativas.